TC de tórax

Descripción de hallazgos:
Vía aérea principal permeable. Tapones mucosos en la vía aérea distal de los lóbulos inferiores. No se identifican focos de condensación ni nódulos sospechosos. Bandas atelectásicas en lóbulo medio y lóbulo inferior izquierdo. No se reconoce derrame pleural. Grandes vasos mediastínicos de calibre y trayecto conservados. Ateromatosis calcificada en arco aórtico y aorta descendente. Corazón de tamaño algo aumentado por dilatación de las cámaras izquierdas. Ateromatosis calcificada de vasos coronarios. No se identifica derrame pericárdico. No se reconoce de adenopatías mediastínicas. Esqueleto sin lesiones traumáticas ni infiltrativas. Espondilosis dorsal. Pequeña hernia hiatal. Lesión focal hepática hipodensa en el lóbulo caudado de 16 mm, de aspecto quístico.

Impresión:
Cardiomegalia. Ateromatosis calcificada aórtica y de vasos coronarios. Pequeña hernia hiatal.